Hallazgos:
Vía aérea principal permeable. Focos de vidrio esmerilado bilaterales, algunos de morfología redondeada, que comprometen todos los lóbulos pulmonares, de distribución predominantemente periférica y predominio en las regiones basales. No se observan focos de condensación, derrame pleural ni neumotórax. Grandes vasos mediastínicos de calibre normal. Corazón de tamaño normal. No se observa derrame pericárdico. No se identifican adenopatías. Esqueleto torácico sin lesiones traumáticas ni destructivas. Leve acuñamiento anterior de C5. Hígado con leve disminución difusa de su densidad. Clips quirúrgicos en el lecho vesicular. Divertículos colónicos, no complicados.

Impresión:
Neumonía multifocal, con patrón altamente sugerente de COVID-19. Esteatosis hepática. Divertículos colónicos, no complicados.